DESCRIPCIÓN DE HALLAZGOS: Examen técnicamente adecuado, con buena opacificación de la arteria pulmonar y sus ramas. No se observan defectos de llene en el árbol arterial pulmonar compatibles con trombos. Tronco de la arteria pulmonar dilatado, mide 37 mm de diámetro, mayor que en estudio previo. Dilatación de las ramas arteriales pulmonares. Cardiomegalia con dilatación de cámaras derechas y aumento de grosor de la pared lateral del VD hasta 6 mm. Calcificaciones coronarias. No se observa derrame pericárdico. No se observa derrame pericárdico. Dilatación de la vena cava inferior y venas hepáticas, con reflujo del contraste. Ateromatosis aórtica y de vasos supraaórticos. Adenopatías prevasculares, paratraqueales superiores e inferiores, subcarinales e hiliares de hasta 19 mm. Árbol traqueo-bronquial principal permeable. Aumento del compromiso pulmonar, caracterizado por opacidades reticulares bilaterales tanto periféricas como peribroncovasculares, que se asocian a bronquiectasias y bronquiolectasias por tracción y opacidades parcheadas en vidrio esmerilado de ambas bases. No se observan focos de condensación ni nódulos sospechosos. Leve enfisema pulmonar paraseptal. Esqueleto torácico sin lesiones traumáticas ni infiltrativas. Material de sutura periférico en el pulmón derecho. Pequeña hernia hiatal por deslizamiento.
IMPRESIÓN DIAGNÓSTICA: Examen sin evidencias de tromboembolismo pulmonar. Enfermedad pulmonar difusa con extensa fibrosis, con patrón no UIP. El vidrio esmerilado de las bases pudiera reflejar exacerbación. Signos de hipertensión pulmonar. Adenopatías mediastínicas e hiliares. Ateromatosis aórtica, supraaórtica y coronaria.